Informe de TC de tórax

Hallazgos:
Árbol tráqueo-bronquial principal permeable. Grandes vasos mediastínicos de trayecto y calibre normal. Pulmones bien insuflados, sin sombras de condensación Focos de opacidades centrolobulillares en vidrio esmerilado en el lobulo superior, inferior y medio del pulmón derecho, algunas de ellas con configuración en “árbol en brote”. No se observa derrame pleural. No se observan linfonodos mediastínicos aumentados de tamaño. Corazón de tamaño normal.

Impresión diagnóstica:
Las opacidades pulmonares centrolobulillares posiblemente guardar relación con un cuadro infeccioso. .